TC de tórax
Descripción de hallazgos: Examen técnicamente adecuado, con buena opacificación de la arteria pulmonar y sus ramas. No se observan defectos de llene en el árbol arterial pulmonar compatibles con trombos. Tronco de la arteria pulmonar de 22 mm de diámetro. Cámaras cardiacas de tamaño conservado, con relación VD/VI < 1. Grandes vasos mediastínicos de calibre normal. Ateromatosis aorto coronaria. No se observan linfonodos mediastínicos aumentados de tamaño. Superficies pleurales y pericardio sin alteraciones. Árbol traqueo-bronquial principal permeable. No se observa focos de condensación. Nódulo pulmonar de 4 mm en el segmento basal lateral del LID, de naturaleza indeterminada. Esqueleto torácico sin lesiones destructivas evidentes.
Impresión: Examen sin evidencias de tromboembolismo pulmonar. Nódulo sólido pulmonar basal derecho, de naturaleza indeterminada. Ateromatosis aorto coronaria.